Tomografía computada de tórax

Hallazgos:
Vía aérea principal permeable. Opacidades en vidrio esmerilado perihiliares bilaterales de predominio en los lóbulos superiores. Engrosamiento del intersticio axial y mínimo engrosamiento septal liso. Atelectasia parcial de los lóbulos inferiores. Moderado derrame pleural bilateral. Grandes vasos mediastínicos de calibre conservado. Pequeñas calcificaciones parietales en la raíz aórtica, arco aórtico y aorta descendente. No se observa calcificación en la aorta ascendente tubular. Corazón aumentada de tamaño, con dilatación apical del VI, posiblemente secuelar isquémico. Calcificaciones coronarias. No se observa derrame pericárdico. Linfonodos mediastínicos de tamaño normal, algunos linfonodos hiliares derechos calcificados. No se observa lesiones óseas de tipo infiltrativo.

Impresión:
Vidrio esmerilado bilateral perihiliar, que puede ser de origen congestivo, parece menos probable origen inflamatorio. Moderado derrame pleural bilateral. Ateromatosis aortocoronaria. Dilatación ventricular izquierda apical.